Tomografía computada de tórax

Hallazgos:
Árbol traqueo-bronquial principal permeable. Pulmones adecuadamente insuflados, sin imágenes de condensación. Nódulo sólido de 6 mm de forma poligonal adherido a la cisura mayor izquierda, compatible con linfonodo intrapulmonar. No se observa nódulos sospechosos. Superficies pleurales y pericardio sin alteraciones. Corazón de tamaño normal. Grandes vasos mediastínicos de trayecto y calibre normales. Ateromatosis cálcica aórtica. No se observa linfonodos mediastínicos aumentados de tamaño. Cambios degenerativos multisegmentarios de la columna dorsal. Tiroides presenta nódulos y crecimiento de tamaño difuso, extendiéndose el lóbulo izquierdo al mediastino superior, determinando disminución del calibre de la tráquea superior. Pequeño nódulo de 9 mm con densidad de tejido adiposo en el espesor del músculo pectoral mayor izquierdo, posiblemente lipoma. Algunos nódulos de Schmörl en columna dorsal. No se observa lesiones óseas infiltrativas.

Impresión diagnóstica:
Examen sin evidencias de diseminación intratorácica de primario conocido. Ateromatosis aórtica. Bocio nodular endotorácico.